TC de tórax

Hallazgos:
Vía aérea principal permeable. No se reconocen lesiones nodulares pulmonares sospechosas ni imágenes de condensación. Grandes vasos mediastínicos de calibre y trayecto conservados.Troncos supraaórticos de calibre normal, permeables. Superficies pleurales y pericardio sin alteraciones. Corazón de tamaño normal. No se identifican adenopatías mediastínicas. Algunos linfonodos axilares izquierdos calcificados. Esqueleto torácico sin lesiones óseas destructivas.

Impresión:
Control Ca gástrico. Examen sin evidencias de diseminación al tórax.